TC de tórax

Hallazgos:
Nódulo de 2 mm de diámetro para cisural en el segmento superior del lóbulo inferior izquierdo. No se observa otra lesión nodular. Las estructuras vasculares mediastínicas no presentan alteraciones. No se observa linfonodos mediastínicos aumentados de tamaño. No se observa derrame pleural. Cámaras cardiacas de tamaño normal.

Impresión:
Pequeño nódulo pulmonar de naturaleza indeterminada en el lóbulo inferior izquierdo.